Tomografía computada de tórax

Hallazgos:
Árbol traqueo-bronquial principal permeable, con algunas secreciones en el lumen de la tráquea. Pulmones sin imágenes de condensación ni nódulos sospechosos. Superficies pleurales y pericardio sin alteraciones. Corazón de tamaño normal. Grandes vasos mediastínicos de trayecto y calibre normales. No se observan linfonodos mediastínicos aumentados de tamaño. Esqueleto torácico sin lesiones traumáticas ni destructivas.

Impresión:
Examen sin hallazgos patológicos.